TOMOGRAFÍA COMPUTADA DE TÓRAX
DESCRIPCIÓN DE HALLAZGOS: Examen técnicamente adecuado, con buena opacificación de la arteria pulmonar y sus ramas. Se observan defectos de llenado que ocupan el centro del lumen del árbol arterial pulmonar del segmento intermediario derecho, basal medial y posterior derecho como también en la rama segmentaria apical izquierda, compatibles con trombos agudos. Tronco de la arteria pulmonar de 29 mm de diámetro, con una relación AP/Aorta > 1. Aumento de tamaño de las cámaras cardíacas derechas, con relación VD/VI < 1. Discreto reflujo del medio de contraste hacia las venas hepáticas. Grandes vasos mediastínicos sin alteraciones. No se observan linfonodos mediastínicos aumentados de tamaño. Árbol traqueo-bronquial principal permeable. Condensación yuxtapleural con morfología en cuña y contenido heterogéneo en “pan remojado” ubicada en el segmento basal posterior derecho. Leve engrosamiento focal de la pleura a ese nivel, sin derrame. Pericardio sin lesiones. Esqueleto torácico sin lesiones traumáticas ni infiltrativas evidentes.
IMPRESIÓN: Examen con evidencias de tromboembolismo pulmonar agudo con algunos signos tomográficos de infarto pulmonar derecho.